Informe de TC de tórax
Descripción de hallazgos: Vía aérea principal permeable. No se observa focos de condensación ni nódulos pulmonares sospechosos. No se identifica derrame pleural. Grandes vasos del mediastino de calibre conservado. No se observa compromiso ateromatoso cálcico en raíz aórtica ni aorta ascendente. Como variante anatómica, la arteria vertebral izquierda nace del arco aórtico. Corazón de tamaño normal. Calcificaciones coronarias. No se observa derrame pericárdico. No se identifica adenopatías mediastínicas. Esqueleto torácico sin lesiones destructivas, Disminución difusa de la densidad hepática.
Impresión diagnóstica: Ateromatosis coronaria. Esteatosis hepática difusa.